TC de tórax
Hallazgos: Examen técnicamente adecuado, con buena opacificación de la arteria pulmonar y sus ramas. No se observan defectos de llene en el árbol arterial pulmonar compatibles con trombos. Tronco de la arteria pulmonar de 33 mm de diámetro. Cámaras cardiacas de tamaño conservado, con relación VD/VI < 1. No se observa derrame pericárdico. Ateromatosis cálcica aórtica, de arterias coronarias, de troncos arteriales supraaórticos y de ramas de la aorta abdominal. Incidentalmente, se visualiza en forma parcial un flap de disección en la arteria mesentérica superior. Adenopatía paratraqueal inferior izquierda de 23 mm. Leve derrame pleural derecho. Árbol traqueo-bronquial principal permeable. Pulmones enfisematosos, con múltiples bulas mayores al lado derecho, la más prominente en el lóbulo inferior, de 12 cm de diámetro, con un nivel líquido y dos imágenes nodulares de 12 mm en su pared. Atelectasias subsegmentarias en el segmento basal posterior del LID, adyacentes a la bula. Opacidades de relleno alveolar en el LII. Adenopatias mediastinicas de hasta 11 mm. Esqueleto torácico sin alteraciones significativas.
Impresión diagnóstica: Examen sin evidencias de tromboembolismo pulmonar. Pulmones de aspecto enfisematoso, con múltiples bulas, la más prominente en el LID, con un nivel líquido y dos imágenes nodulares en su pared, que pueden tener un origen neoplásico. Opacidades de relleno alveolar en el LII, que pueden corresponder a una condensación de origen infeccioso, menos probablemente a focos de hemorragia alveolar. Leve derrame pleural derecho. Signos de hipertensión pulmonar. Adenopatías mediastinicas. Ateromatosis cálcica de la aorta y sus ramas principales. Flap de disección en la arteria mesentérica superior, parcialmente visualizado. Se sugiere complementar el estudio con Angio-TC de abdomen y pelvis.